Informe de TC de tórax

Hallazgos:
Se compara con examen de 2012. Hallazgos. Vía aérea principal permeable, con algunas secreciones en la tráquea. Engrosamiento difuso de las paredes bronquiales. Enfisema pulmonar paraseptal sustancial y centrolobulillar moderado. No se observa focos de condensación. Opacidad alveolar peribroncovascular de márgenes poco definidos ubicada en el segmento apical del lóbulo superior derecho (imagen 67), de aproximadamente 17 mm en su eje mayor y que no estaba presente en examen previo. No se observa derrame pleural. Ascenso de la cúpula frénica izquierda. Marcado aumento de tamaño la glándula tiroides a expensas de un nódulo sólido del lóbulo izquierdo, que determina desplazamiento de la tráquea hacia la derecha y se insinúa en el mediastino superior, mide aproximadamente 6 cm en el eje anteroposterior y ha aumentado respecto a examen previo. Otros nódulos pequeños en el lóbulo derecho. Grandes vasos mediastínicos de calibre normal. Calcificaciones parietales aórticas. Corazón tamaño normal, no se observa derrame pericárdico. No se observaron adenopatías. Secuela de fractura del sexto arco costal anterior derecho. Lesión focal hepática hipodensa de 14 mm en el segmento IV B, pudiera ser un quiste.

Impresión diagnóstica:
Enfisema pulmonar. Opacidad pulmonar focal apical derecha de naturaleza indeterminada. Ateromatosis aórtica. Bocio nodular, con gran nódulo izquierdo, de mayor tamaño en examen previo.